DESCRIPCIÓN DE HALLAZGOS:
Árbol traqueo-bronquial principal permeable. Pulmones con opacidades pulmonares bilaterales de vidrio esmerilado, parcheadas, de ubicación periféricas y predominio subpleural y en los lóbulos inferiores, que compromete todos los lóbulos pulmonares. Condensación pulmonar parcheada subpleural en el segmento basal posterior derecho. Atelectasias lineales en los segmentos basales posteriores y laterales de ambas bases pulmonares. No se identifica derrame pleural. Pericardio fino. Corazón de tamaño normal. Grandes vasos mediastínicos de trayecto y calibre normales. Leve ateromatosis calcificada aórtica - coronaria. Linfonodo paratraqueal inferior derecho aumentado de tamaño de 11 mm de diámetro, linfonodos subcarinales prominentes. Esqueleto torácico sin lesiones traumáticas ni infiltrativas evidentes. Las porciones visibles del abdomen destaca pequeña calcificación hepática de 8 mm de diámetro en el segmento VI.

IMPRESIÓN:
Neumonía multifocal que compromete todo los lóbulos pulmonares, con hallazgos típicos de neumonía por COVID 19. Leve ateromatosis calcificada aórtico-coronario. Adenopatía paratraqueal inferior derecha.